TC de tórax

Descripción de hallazgos:
Falta de homogeinización del contraste en ramas principales de la arteria pulmonar. En estas condiciones no se observan defectos de llene en el árbol arterial pulmonar compatibles con trombos en ramas principales o segmentarias. Tronco de la arteria pulmonar de 25 mm de diámetro. Cámaras cardiacas de tamaño conservado, con relación VD/VI < 1. Grandes vasos mediastínicos sin alteraciones. Ateromatosis cálcica del cayado aórtico. No se observan linfonodos mediastínicos aumentados de tamaño. No se observa derrame pleural. Árbol traqueo-bronquial principal permeable. Opacidades residuales pleuroapicales bilaterales. Atelectasia subsegmentaria en el segmento basal anterior y basal lateral, del lóbulo inferior derecho y del segmento lingular inferior del lóbulo superior izquierdo. Pequeños linfonodos en el segmento anterior de lóbulo superior izquierdo (imagen 71). Linfonodos hiliares prominentes. Esqueleto torácico sin lesiones significativas.

Impresión diagnóstica:
Examen sin evidencias de tromboembolismo pulmonar. Ateromatosis cálcica aórtica. Adenopatías hiliares.